Tomografía computada de tórax

Hallazgos:
Se logra adecuado contraste a nivel de arteria pulmonar y sus ramas segmentarias. No se identifican defectos de llene endoluminales compatibles con trombos. Arteria pulmonar de calibre aumentado, mide hasta 31 mm a nivel de bifurcación La relación ventrículo derecho - ventrículo izquierdo es menor a 1 y no se observa desviación del tabique interventricular hacia la izquierda. Aorta torácica a nivel valvular, del cayado, ascendente y descendente torácica de calibre normal y permeable. Se observan algunas placas cálcicas parietales marginales. Calcificación parietal en arteria descendente anterior. Troncos arteriales supraaórticos de calibre normal y permeables. Corazón de tamaño normal. Árbol tráqueo-bronquial principal de calibre normal y permeable. Pulmones bien insuflados, sin imágenes de condensación. Enfisema centrolobulillar asociado a la presencia de bulas en ambos campos pulmonares de hasta 15 mm. En segmento superior de LID se observa un nódulo de 4 mm y otro de 2 mm en segmento lateral de LM. No hay derrame pleural ni neumotórax. No se observa linfonodos mediastínicos mayores a 10 mm.

Impresión:
Aumento de calibre de arteria pulmonar. Pequeños nódulos pulmonares de naturaleza indeterminda. Leve enfisema pulmonar. Ateromatosis aórtica.